Informe de TC de tórax

Descripción de hallazgos:
Vía aérea principal permeable. Leve engrosamiento de las paredes bronquiales bilateral. Dilatación bronquial de predominio cilíndrico en los lóbulos inferiores, língula y lóbulo medio. Leve enfisema pulmonar paraseptal y centrolobulillar bilateral. No se observan imágenes de condensación. Fenómenos atelectásicos en los lóbulos inferiores. Tenue patrón en mosaico que puede ser secundario a obstrucción de la vía aérea distal. No se observa derrame pleural ni neumotórax. Grandes vasos mediastínicos de trayecto y calibre conservados, con placa de ateroma parietales aórticas. Corazón de tamaño normal. Calcificaciones en arterias coronarias. Linfonodos mediastínicos de tamaño normal.

Impresión diagnóstica:
Enfisema pulmonar leve. Bronquiectasias basales bilaterales. Hallazgos sugerentes de obstrucción de la vía aérea distal. Ateromatosis cálcica aórtica y de arterias coronarias.